Informe de TC de tórax
Hallazgos: Tráquea, bronquios fuentes y bronquios segmentarios permeables, con secreciones en bronquios subsegmentarios basales inferiores bilaterales. Tubo traqueal a 55 mm de la carina bien situado. Derrame pleural bilateral de moderada cuantía mayor a derecha, asociado a atelectasia pasiva izquierda y atelectasia-condensación de lóbulo inferior derecho. Enfisema pulmonar severo centrolobulillar y paraseptal de predominio en lóbulos superiores. No se observa derrame pericárdico. Corazón de tamaño levemente aumentado. Grandes vasos mediastínicos de calibre y trayecto conservado. Como variante anatómica se observa nacimiento de arteria vertebral izquierda del arco aórtico. Catéter venoso central subclavio derecho con extremo distal en vena cava superior y sonda enteral avanzada al estómago. Placas ateromatosas calcificadas de pared aórtica, arterias coronarias y vasos supraaórticos. Arteria pulmonar mide 27 mm. Aneurisma de aorta abdominal suprarrenal asociado a trombo mural a nivel de la emergencia de la arterias renales, no obstructivo. No se observan linfonodos aumentados de tamaño en el mediastino, pequeño linfonodo de 5 mm en el tejido adiposo epipericárdico izquierdo. Fractura por aplastamiento del cuerpo vertebral T12, que se observa disminuido de altura y esclerótico.
Impresión: Derrame pleural bilateral mayor a derecha asociado a atelectasia-condensación de LID y atelectasia pasiva izquierda. Enfisema pulmonar severo. Aneurisma de aorta abdominal suprarrenal. Fractura flexo compresiva no reciente del cuerpo vertebral T12.